Hallazgos:
Vía aérea principal permeable, con engrosamiento difuso de las paredes bronquiales. Enfisema pulmonar centrolobulillar confluente bilateral. Nódulos y masas pulmonares bilaterales de distribución aleatoria, de distintos tamaños, algunas confluentes, las mayores en las bases pulmonares, una masa basal posterior en el lóbulo inferior a derecha de 6,5 cm y otra basal posterior izquierda de 5,1 cm, algunas determinan compresión y amputación de estructuras broncovasculares. Leve engrosamiento septal en los lóbulos superiores liso. Líquido pleural laminar bilateral. Aumento de calibre del tronco de la arteria pulmonar, mide 34 mm. Corazón de tamaño normal. Densas calcificaciones en el anillo mitral. Calcificaciones coronarias. No se observa derrame pericárdico. Pequeña hernia hiatal por deslizamiento. Nódulos hipodensos tiroideos bilaterales. Linfonodos paratraqueal inferior derecho de 10 mm, subcarinal de 9 mm y retrocrural izquierdo de 7 mm en el eje menor. Disminución de altura del cuerpo vertebral T9, no se observan lesiones infiltrativas. Secuela de fractura del 10º arco costal posterior derecho.

Impresión:
Nódulos y masas pulmonares bilaterales de aspecto neoplásico. Parece menos probable origen infeccioso. Adenopatías mediastínicas. Dilatación de la arteria pulmonar. Enfisema pulmonar. Ateromatosis coronaria. Nódulos tiroideos. Pequeña hernia hiatal.